Tomografía computada de tórax
Hallazgos: Arbol tráqueo bronquial principal permeable. Masa espiculada de 3.5 cm. ubicada en la región central del lóbulo superior izquierdo, con algunas áreas de cavitación. Hay finas opacidades de distribución centro-lobulillar a nivel del lóbulo medio. Numerosas adenopatías en el hilio pulmonar izquierdo, subcarinales, paratraqueales superiores e inferiores y pre-vasculares, que determinan una estenosis relativa de la arteria pulmonar interlobar izquierda a nivel del hilio y de la vena cava superior, si bien se demuestran permeables. Derrame pleural izquierdo de leve cuantía. Aorta y arteria pulmonar permeables. Lesiones óseas líticas y escleróticas comprometiendo la mayoría de los cuerpos vertebrales dorsales, y los arcos costales inferiores bilateral mayor a izquierda, también se observa lesiones óseas de similares características en la cabeza de la clavícula derecha y en la escápula derecha, a nivel costal inferior izquierdo en algunas de estas lesiones se asocian fracturas en hueso patológico.
Impresión: Los hallazgos son compatibles con una neoplasia broncogénica de lóbulo superior izquierdo, asociada a extensa diseminación ganglionar mediastínica e implantes óseos vertebrales y costales, algunos de estos últimos asociados a fracturas en hueso patológico. /addendum 3/4/2011 Addendum escrito por: DR [NOMBRE] Addendum: Al comparar con placas de TAC de octubre año 2010 se observa que la lesion primaria y las adenopatias mediastinicas permanecen de similar tamaño y que no se han hecho evidentes nuevas lesiones intratoracicas. No se logra evaluar evolutivamente el compromiso oseo, pues no disponemos de placas previas en ventana osea.